DESCRIPCIÓN DE HALLAZGOS:
Vía aérea principal permeable. Trazas de enfisema centroacinar y paraseptal leve. No se observan imágenes de condensación ni nódulos sospechosos. Bandas parenquimatosas basales bilaterales. No se identifica derrame pleural ni pericárdico. Corazón de tamaño normal. Extensa calcificación de vasos coronarios. Grandes vasos mediastínicos de calibre normal. El tronco de la arteria pulmonar mide 20 mm. Ateromatosis aórtica y de vasos supraaórticos. No se observan linfonodos mayores de 10 mm. No se evidencian lesiones óseas de aspecto destructivo. Fractura antigua del aspecto anterolateral del tercer arco costal izquierdo. Cambios degenerativos en columna cervicodorsal. Hígado con granuloma calcificado de 4 mm en el lóbulo derecho. Nódulo suprarrenal izquierdo de 10 mm y -5 UH, compatible con adenoma.

IMPRESIÓN:
Enfisema pulmonar leve. Ateromatosis aortocoronaria y de vasos supraaórticos. Adenoma suprarrenal izquierdo.